Informe de TC de tórax

Descripción de hallazgos:
Tráquea y bronquios principales permeables. Atelectasia de aspecto cicatricial del lóbulo inferior izquierdo, el cual se advierte completamente colapsado, adosado al borde mediastínico izquierdo, asociado a distorsión de los lúmenes bronquiales y calcificaciones. Existe hiperinsuflación compensatoria del campo pulmonar izquierdo predominando el segmento lingular inferior, el cual presenta una bula de 4,5 cm. Mínimo enfisema subpleural en ambos vértices pulmonares. Banda parenquimatosa de aspecto cicatricial en segmento lateral del lóbulo medio. No observo derrame pleural. En el mediastino no se observa adenopatías. La aorta y la arteria pulmonar son de calibre normal, significativa disminución de calibre de arteria interlobar y vena pulmonar inferior izquierdas. Finas calcificaciones aórticas.

Impresión diagnóstica:
Atelectasia cicatricial crónica del lóbulo inferior izquierdo. Hiperinsuflación compensatoria del lóbulo superior izquierdo y língula. Mínimo enfisema. Leve ateromatosis aórtica.